Tomografía computada de tórax
Hallazgos: Aorta torácica de calibre conservado, elongada en tercio distal del segmento descendente. Presenta placas ateromatosas calcificadas aórticas y de vasos supraaórticos. Medidas de la aorta: Segmento Medida (mm) Anillo valvular aórtico 28 x 24 Porción sinusal 31 x 30 x 32 Unión sino-tubular 29 Aorta ascendente proximal 37 Aorta ascendente distal 38 Arco aórtico transverso 35 Arco aórtico distal 36 Istmo 26 Aorta descendente 25 Aorta infradiafragmática 28 Aorta a la altura del tronco celíaco 26 Aorta a la altura de la arteria mesentérica superior 23 Aorta a la altura de las arterias renales 20 Aorta infrarrenal 17 Tronco de la arteria pulmonar de 28 mm de diámetro. Corazón de tamaño normal. Pequeña calcificación en plano valvular aórtico. No se identifica derrame pericárdico. Arterias coronarias de trayecto y calibre conservado, sin placas de ateroma o estenosis. Linfonodos mediastínicos de tamaño normal. No se observa derrame pleural ni neumotórax. Árbol traqueo-bronquial principal permeable. Pulmones sin imágenes de condensación ni nódulos de aspecto sospechoso. Leve enfisema paraseptal en ambos ápices pulmonares. Bloque vertebral que compromete los cuerpos T10, T11 y T12, determina aumento de la cifosis dorsal.
Impresión diagnóstica: Leve ateromatosis aórtica y del plano valvular aórtico. Leve enfisema pulmonar. Bloque vertebral a nivel de T10, T11 y T12.